INFORME DE TC DE TÓRAX

HALLAZGOS:
Árbol tráqueo-bronquial principal permeable. Pequeño traqueocele póstero-lateral derecho. Disminución de volumen pulmonar bilateral. Elementos de fibrosis pulmonar, caracterizados por panal de abejas distribuido principalmente en bases y regiones subpleurales, asociado a opacidades bronquiectasias y bronquiolectasias por tracción. Tenue vidrio esmerilado en LII. No se observa nódulos pulmonares sospechosos. No se observa derrame pleural. Corazón de tamaño normal. Grandes vasos mediastínicos de trayecto conservado. Dilatación del tronco de la arteria pulmonar, mide 33 mm. Adenopatías hiliares bilaterales, paratraqueales superiores e inferiores derechas, prevasculares, paraaórticas, subaórticas y cervicales inferiores de hasta 17 mm. No se observa lesiones óseas traumáticas ni destructivas en el esqueleto torácico.

IMPRESIÓN:
Enfermedad pulmonar intersticial difusa fibrosante, con patrón UIP. Vidrio esmerilado LII, inespecífico, puede estar en contexto inflamatorio o corresponder a exacerbación de enfermedad de base. Dilatación del tronco de la arteria pulmonar que corresponder a hipertensión pulmonar. Adenopatías mediastínicas e hiliares, inespecíficas, pueden estar en contexto de enfermedad pulmonar difusa.